Tomografía computada de tórax

Hallazgos:
Examen técnicamente adecuado, con buena opacificación de la arteria pulmonar y sus ramas. Defecto de llene hipodenso en la rama pulmonar arterial del segmento lingular del lóbulo superior izquierdo, compatible con trombo. Defecto de llene puntiforme en la rama arterial pulmonar del segmento anterior del lóbulo superior derecho, sugerente de trombo. Tronco de la arteria pulmonar de 27 mm de diámetro. Relación VD/VI < 1. Aumento de tamaño de cámaras cardiacas, principalmente ventrículos derecho e izquierdo. Dilatación de aorta torácica. La aorta ascendente mide hasta 44mm de diámetro y la torácica descendente hasta 33mm. Placas ateromatosas cálcicas marginales aórticas. Calcificaciones de válvula aórtica. Ateromatosis cálcica aórtica. No se observan linfonodos mediastínicos aumentados de tamaño. No se observa derrame pleural ni pericárdico. Árbol traqueo-bronquial principal permeable. Pulmones hipoinsuflados con fenómenos hipoventilatorios en ambas bases pulmonares. No se observan imágenes de condensación. Bulas periféricas de hasta 30mm en el lóbulo medio. Imagen nodular de 8mm en relación a la cisura menor, que podría corresponder a un linfonodo. No se observan nódulos de aspecto sospechoso.

Impresión diagnóstica:
Signos de tromboembolismo pulmonary segmentario bilateral. Dilatación de aorta torácica. Ateromatosis cálcica aórtica y coronaria.